TC de tórax

Descripción de hallazgos:
Tubo endotraqueal avanzado hasta bronquio principal derecho. Se avisa a medico residente Traquea y bronquios principales permeables. Foco de relleno alveolar en el segmento posterior del lóbulo superior derecho asociado a la presencia de atelectasias pasivas basales de ambos lóbulos inferiores, de predominio a izquierda. Leve derrame pleural izquierdo Corazón de tamaño normal Arco aortico de calibre conservado

Impresión diagnóstica:
Foco de condensación en el lóbulo superior derecho que pudiera corresponder a un foco de contusion pulmonar. Atelectasias pasivas bibasales. Leve derrame pleural izquierdo